Hallazgos: Nódulos pulmonares sólidos de 6 mm en el segmento superior del lóbulo inferior derecho (152) y otro de 4 mm en el segmento medial del lóbulo medio (160). Pequeño nódulo de 3 mm en el segmento posterior del lóbulo superior derecho (imagen 101) Opacidades reticulares periféricas basales y bronquiolectasias por tracción. No se identifica panal. Leve enfisema pulmonar paraseptal. No se identifica focos de condensación. No se observa derrame pleural ni pericárdico. No se identifica linfonodos mediastínicos mayores 10 mm. Grandes vasos mediastínicos de trayecto y calibre normal. Corazón de tamaño normal. No se identifica lesiones óseas traumáticas o destructivas en el esqueleto torácico.
Impresión: Nódulos pulmonares derechos de naturaleza indeterminada. Enfermedad pulmonar difusa con algunos elementos de fibrosis, con patrón de probable UIP. Mínimo enfisema pulmonar.